INFORME DE TC DE TÓRAX

DESCRIPCIÓN DE HALLAZGOS:
Adecuado contraste de la arteria pulmonar y sus ramas principales. No se observa defectos de llene sugerentes de trombos. Tronco arterial pulmonar de calibre normal. Cámaras cardíacas de tamaño normal, con una relación VD / VI menor de 1. No se observa derrame pericárdico. Extensas calcificaciones coronarias. Aorta torácica de calibre normal. No se observa adenopatías mediastínicas. Vía aérea principal permeable. Atelectasias bibasales. Algunos fenómenos de impactación mucosa de la vía aérea periférica. No se observa focos de condensación ni nódulos pulmonares sospechosos. Derrame pleural laminar bilateral. Pequeña hernia hiatal por deslizamiento. Catéter yugular izquierdo con extremo distal en vena innominada. Artrodesis de columna dorsal. Mínimo enfisema de partes blandas dorsolumbar izquierdo. Signos de mastectomía derecha.

IMPRESIÓN:
Sin evidencias de tromboembolismo pulmonar. Derrame pleural laminar bilateral. Ateromatosis coronaria. Pequeña hernia hiatal.